TC de tórax
Hallazgos: Persiste un hematoma mural de la aorta que se inicia a nivel de la unión sino tubular, se extiende comprometiendo la aorta ascendente en el segmento tubular y el tercio proximal del arco aórtico, tiene un espesor de hasta 23 mm, y su contenido presenta áreas hiperdensas compatibles con sangrado reciente. Hay áreas de interrupción de la íntima con colecciones intra murales de medio de contraste en el arco proximal cara anterior, y aorta ascendente tercio superior, de leve mayor volumen con respecto a estudio previo. No observo áreas de disección clásica. La aorta descendente no presenta signos de aneurisma o disección, sólo ateroma parcialmente calcificado leve. En este estudio que se realizó con técnica gatillada, se demostró adecuada permeabilidad de ambas arterias coronarias las que no presentan hematoma mural asociado. Tampoco observo compromiso del plano de la válvula aórtica. Persiste un derrame pericardico levemente hiperdenso con espesor de hasta 10 mm sin variación, ni colapso de cavidades. Derrame pleural izquierdo de leve cuantía y derecho laminar. En forma incidental se observa un defecto redondeado en la región apical del ventrículo derecho de 8 mm compatible con un trombo. Corazón de tamaño moderadamente aumentada con crecimiento y cavidades derechas. El resto del estudio no ofrece variaciones significativas.
Impresión: Control de hematoma intra mural tipo A de Stanford con compromiso de la aorta ascendente y tercio proximal del arco, cuyo espesor no ha variado respecto a control previo. Colecciones de contraste intramurales de leve mayor volumen. Orígenes coronarios y plano valvular aórtico indemnes. Ateroma leve de aorta descendente. Leve derrame pericárdico, derrame pleural izquierdo moderado y derecho mínimo. El resto del estudio no ofrece variaciones significativas que consignar.